HALLAZGOS: Árbol traqueo-bronquial principal permeable. Persisten algunas imágenes de impactación mucosa bronquial más abundante hacia ambos lóbulos inferiores, particularmente a izquierda. Prácticamente se han resuelto las opacidades pulmonares en vidrio esmerilado y focos de relleno alveolar visibles en examen previo, persistiendo escasas opacidades nodulares centrolobulillares en lóbulo inferior izquierdo. Las lesiones quísticas y cavitadas del lóbulo superior derecho y base izquierda ya no son evidentes, siendo sólo visible un pequeño quiste en el segmento superior del lóbulo inferior izquierdo de 7 mm. Bronquiectasias cilíndricas en los segmentos basales del lóbulo inferior izquierdo. Atelectasia en bases. Banda parenquimatosa retráctil en el segmento posterior del lóbulo superior derecho, sin variación significativa. Se ha resuelto el derrame pleural izquierdo. Corazón de tamaño normal. Pericardio sin alteraciones. Tronco de la arteria pulmonar mide 30 mm, sin cambios. Restos de los grandes vasos mediastínicos de calibre conservados. También han disminuido de tamaño de las adenopatías, particularmente las prevasculares e hiliares. La de mayor tamaño subcarinal de 12 mm. En el esqueleto torácico no se observan lesiones óseas destructivas. Catéter venoso subclavio izquierdo con extremo distal en unión cavo atrial. Resto sin cambios.
IMPRESIÓN: Significativa disminución del compromiso pulmonar inflamatorio- infeccioso. y del derrame pleural izquierdo. Persisten sólo algunas imágenes de impactación mucosa bronquial y escasas opacidades nodulares centrolobulillares en base pulmonar izquierda. Adenopatías axilares, hiliares y mediastínicas, de menor tamaño. Resto sin cambios significativos.